Informe de TC de tórax
Hallazgos: Árbol tráqueo-bronquial principal permeable. Pulmones adecuadamente insuflados sin imágenes de condensación. Nódulos pulmonares bilaterales de hasta 4 mm, sin cambios significativos respecto a estudio previo. Superficies pleurales y pericardio sin alteraciones. Corazón de tamaño normal. Grandes vasos mediastínicos de calibre y trayecto conservados. No se observa linfonodos mediastínicos aumentados de tamaño. Esqueleto torácico sin lesiones de aspecto agresivo.
Impresión: Pequeños nódulos pulmonares de naturaleza indeterminada, sin cambios respecto a estudio previo.